HALLAZGOS: Tráquea y bronquios fuentes permeables. Severo derrame pleural unilateral izquierdo, homogéneo en este estudio sin contraste, con densidad de líquido (14 UH), que ocupa la totalidad del hemitórax izquierdo, determinando una atelectasia pulmonar izquierda completa y leve desplazamiento del mediastino hacia contralateral. No se observa derrame pleural derecho. Se identifica en el segmento posterior del LSD y en el segmento basal posterior del LID dos focos de condensación, el superior de morfología cuneiforme y base pleural, y el inferior rodeado de vidrio esmerilado, los cuales podrían corresponder a focos de infarto pulmonar en contexto de su patología de base. Corazón de tamaño aumentado. Tronco de la arteria pulmonar dilatado hasta 32 mm. Aorta con múltiples placas ateromatosas calcificadas. Resto de grandes vasos mediastínicos de trayecto y calibre normales. No se identifican adenopatías mediastínicas e hiliares. Esqueleto torácico sin lesiones de carácter destructivo. Marcados cambios degenerativos multisegmentarios. Fractura por acuñamiento de T11. Retrolistesis de T12.
IMPRESIÓN: Severo derrame pleural unilateral izquierdo, con moderado efecto de masa sobre estructuras mediastínicas, asociado a una atelectasia completa del pulmón izquierdo. Cardiomegalia. Dilatación de la arteria pulmonar. Ateromatosis aórtica. Espondilosis dorsal multisegmentaria, asociada a fractura por acuñamiento de T11 y retrolistesis de T12